Hallazgos: Arbol tráqueo-bronquial principal permeable. Grandes vasos mediastínicos de trayecto y calibre normal. Pulmones bien insuflados, sin sombras de condensación ni nódulos. No se observa derrame pleural ni pericárdico. No se observa linfonodos mediastínicos aumentados de tamaño. Corazón de tamaño normal. No se observan lesiones del esqueleto torácico
Impresión: Examen sin hallazgos patológicos.